Descripción de hallazgos:
Artefacto por movimiento respiratorio. Vía aérea principal permeable. No se observa focos de condensación ni nódulos pulmonares sospechosos. Atelectasias bibasales. No se observa derrame pleural. Grandes vasos mediastínicos permeables, con calcificaciones parietales y en troncos supraaórticos. Corazón de tamaño normal. Calcificaciones coronarias. No se observa derrame pericárdico. Linfonodos mediastínicos paratraqueales inferiores izquierdos y paracardiacos derechos de hasta 10 mm. Linfonodos cervicales inferiores izquierdos aumentados de tamaño hasta 23 mm. No se observa adenopatías axilares ni hiliares. Esqueleto sin lesiones infiltrativas.

Impresión:
Adenopatías cervicales inferiores izquierdas y mediastínicas. Ateromatosis aortocoronaria y de troncos supraaórticos.